DESCRIPCIÓN DE HALLAZGOS: Tráquea y bronquios principales permeables. Han aparecido al menos dos nódulos pulmonares sólidos con un tenue halo de vidrio esmerilado, el de mayor tamaño mide hasta 22 mm y se ubica en el segmento apical del lóbulo superior derecho y otro nódulo pulmonar sólido de 9 mm en el mismo segmento. Nódulo sólido en el segmento superior del lóbulo inferior izquierdo (imagen 127). Similar tamaño y densidad de los nódulos pulmonares bilaterales ya presentes en estudio previo, actualmente miden entre 5 y 3 mm. Persisten las bandas atelectásicas en língula y en ambos lóbulos inferiores. Opacidades en vidrio esmerilado de predominio central. Superficies pleurales sin alteraciones evidentes, no se identifica derrame pleural significativo. Corazón de tamaño normal. Grandes vasos mediastínicos permeables, de calibre y trayecto conservados. No identifico adenopatías mediastínicas ni hiliares. No se identifican lesiones óseas de aspecto destructivo en el esqueleto torácico.
IMPRESIÓN DIAGNÓSTICA: Aparición de nódulos pulmonares de aspecto inflamatorio, considerar aspergilosis angioinvasiva. Estabilidad en el tamaño y densidad de los nódulos pulmonares bilaterales, presentes en estudio previo. Resto del estudio sin nuevos hallazgos de relevancia que consignar.